Tomografía computada de tórax
Descripción de hallazgos: Árbol traqueo-bronquial principal permeable. No se observan imágenes de condensación. Nódulos pulmonares de 5 y 4 mm en segmento basal posterior del lóbulo inferior derecho (imagen 149) y basal lateral del lóbulo inferior izquierdo (imagen 138) respectivamente. No se observan otros nódulos mayores de 4 mm. Pequeño nódulo calcificado en lóbulo inferior izquierdo, benigno. Grandes vasos mediastínicos de calibre trayecto normales. Placas ateromatosas calcificadas en aorta y vasos supraaórticos. Corazón de tamaño normal. Calcificaciones en el plano valvular mitral. Dos adenopatías epipericárdicos de 6 mm. Adenopatía cervical inferior izquierda de 10 mm en su eje axial mayor y algunos linfonodos retropectorales derechos. Esqueleto torácico sin lesiones infiltrativas evidentes. En segmentos visibles del abdomen se observan signos de hepático crónico, con imagen masiforme en la cúpula hepática, acorde con antecedentes de hepatocarcinoma ya conocido. Cálculo de 4 mm en grupo calicial superior del riñón izquierdo, no obstructivo.
Impresión diagnóstica: Pequeños nódulos pulmonares, de naturaleza indeterminada. Adenopatías epipericárdicas y cervical izquierda inferior, indeterminadas. Ateromatosis aórtica y de vasos supraaórticos. Daño hepático crónico con lesión focal hepática conocida (hepatocarcinoma) Nefrolitiasis izquierda, no obstructiva.